Informe de TC de tórax

Hallazgos:
En el territorio vascular pulmonar no se observan defectos de llene que sugieran tromboembolismo actual. El tronco de la arteria pulmonar es de calibre normal y la relación ventrículo derecho - ventrículo izquierdo es menor de uno. Ateromatosis cálcica de la aorta. En el parénquima pulmonar persiste un nódulo en el segmento anterior del lóbulo superior y otro de la língula de 5 y 6 mm respectivamente, ambos sin cambios al comparar con estudio anterior. Opacidades lineales de aspecto hipoventilatorio basal bilateral. No se observa derrame pleural.

Impresión:
Examen negativo para tromboembolismo pulmonar. Nódulos pulmonares izquierdos sin cambios al comparar con estudio previo.